Tomografía computada de tórax

Descripción de hallazgos:
Árbol traqueo-bronquial principal permeable. Nódulos calcificados (2) en los segmentos basal posterior y ápico posterior izquierdos, benignos. Tenues opacidades subpleurales en ambas bases por hipoinsuflación (disminuyen en forma significativa en cortes en prono). Superficies pleurales y pericardio sin alteraciones. Corazón de tamaño normal. Calcificaciones en el plano valvular aórtico. Grandes vasos mediastínicos de trayecto y calibre normales. Ateromatosis aórtica y de troncos supraaórticos. No se observan linfonodos mediastínicos aumentados de tamaño. Linfonodos calcificados subaórticos e hiliar derecho. Esqueleto torácico sin lesiones traumáticas ni infiltrativas evidentes.

Impresión diagnóstica:
Ateromatosis aórtica y de troncos supraórticos.